TC de tórax
Descripción de hallazgos: Traquea y bronquios principales permeables y de calibre conservado. Escasas secreciones en el lumen traqueal. No se observan nódulos pulmonares, focos de condensación ni signos de enfermedad intersticial. Superficies pleurales normales. Grandes vasos de configuración y calibre conservado. Ateromatosis aórtica. Corazón de tamaño normal. No se observa linfonodos hiliares o mediastínicos aumentados de tamaño.
Impresión diagnóstica: Ateromatosis aórtica y de arterias coronarias. No se identifican signos sugerentes de diseminación secundaria intra torácica.